INFORME DE TC DE TÓRAX
HALLAZGOS: Árbol traqueo-bronquial principal permeable. Foco de condensación entre los segmentos basal lateral y basal anteromedial del lóbulo inferior izquierdo. Superficies pleurales y pericardio sin alteraciones. Corazón de tamaño normal. Grandes vasos mediastínicos de trayecto y calibre normales. Como variante anatómica se identifica vena hemiacigos accesoria con drenaje en vena innominada izquierda. No se observan linfonodos mediastínicos mayores de 10 mm de diámetro menor. Linfonodos hiliares izquierdos levemente aumentados de tamaño. Esqueleto torácico sin lesiones traumáticas ni infiltrativas evidentes.
IMPRESIÓN DIAGNÓSTICA: Foco de condensación en lóbulo inferior izquierdo, compatible con neumonia.